INFORME DE TC DE TÓRAX

HALLAZGOS:
Árbol traqueobronquial principal permeable. Alteración difusa de la arquitectura pulmonar caracterizada por panalización, opacidad reticular fina, algunos quistes aislados, y bronquiectasias por tracción, se distribuyen en la región cortical de ambos campos, con predominio basal. Opacidad focal de relleno alveolar en la periferia del lóbulo medio, de base pleural (imagen 186) de aproximadamente 5 cm. Corazón y vasos mediastínicos de calibre normal, moderada calcificación aórtica y coronaria. Adenopatías paratraqueales derechas y subcarinales, estas últimas la de mayor tamaño alcanzan 25 mm. En imágenes de abdomen superior se observa disminución de tamaño del riñón derecho.

IMPRESIÓN DIAGNÓSTICA:
Enfermedad pulmonar difusa fibrosa de patrón consistente con UIP. Opacidad focal de relleno alveolar en lóbulo medio, se sugiere controlar con tomografía en 6 a 8 semanas y de persistir considerar sospechosa de lesión neoplásica. Adenopatías mediastínicas, la mayor tamaño en ubicación subcarinal. Dimensiones del tamaño del riñón derecho. Ateromatosis cálcica aortocoronaria.